Informe de TC de tórax

Hallazgos:
Árbol traqueo-bronquial principal permeable. Atelectasia cicatricial de los segmentos anterior y apical del LSD asociado a bronquiectasias. No se observan nódulos pulmonares sospechosos. Pequeño nódulo calcificado de 2 mm en el lóbulo superior izquierdo. No se observan imágenes de condensación. Bandas atelectásicas bibasales. Superficies pleurales sin alteraciones. Corazón de tamaño normal. Leve derrame pericárdico.} Grandes vasos mediastínicos de trayecto y calibre normales. No se observan linfonodos mediastínicos aumentados de tamaño. Esqueleto torácico sin lesiones traumáticas evidentes. Cambios degenerativos a nivel de columna cervical baja.

Impresión diagnóstica:
Atelectasia y bronquiectasias de aspecto cicatricial en el lóbulo superior derecho. Bandas atelectásicas bibasales. Leve derrame pericárdico.